TC de tórax
Hallazgos: Tráquea y bronquios permeables. Secreciones en la tráquea. Derrame pleural bilateral mayor a derecha, con densidad en rango líquido, sin evidente engrosamiento pleural con uso de contraste endovenoso. El lado izquierdo esta tabicado, con un tabique hacia la región anterior y otra hacia medial. Atelectasias subsegmentarias en el lóbulo medio. Condensación y disminución de volumen del segmento basal anterior y medial del lóbulo inferior derecho. Pequeños nódulos pulmonares derechos no mayores de 5 mm. Aumento de calibre del tronco de la arteria pulmonar, mide 33 mm. Corazón aumentado difusamente de tamaño. En la válvula mitral se observa una formación pseudo nodular, de contorno irregular, que relaciona con la valva anterior y las cuerdas tendíneas a este nivel. No se observa derrame pericárdico. Linfonodos hiliares y mediastínicos de tamaño normal. Hernia de Boschdaleck derecha con contenido adiposo. No se observan lesiones óseas destructivas. Hernia hiatal por deslizamiento. Aplastamiento parcial del cuerpo vertebral T12, Las imágenes del abdomen superior muestran riñón izquierdo hipodenso.
Impresión: Derrame pleural bilateral mayor a derecha. Condensación y atelectasia en el segmento basal anterior y medial del lóbulo inferior derecho. Pequeños nódulos pulmonares derechos de naturaleza indeterminada. Cardiomegalia. Imagen de partes blandas en relación a la valva anterior de la mitral. Hernia hiatal por deslizamiento. Alteración renal izquierda, se sugiere caracterizar con TC de abdomen.